TC DE TÓRAX
HALLAZGOS: Tráquea y bronquios principales permeables. Las opacidades nodulares en vidrio esmerilado del segmento anterior del LSD ya conocidas en examen previo, no presentan variaciones significativas de tamaño, miden hasta 12 mm (Imagen 127). El resto la opacidad en vidrio esmerilado visible en estudio previo se ha resuelto y han aparecido otros focos de vidrio esmerilado distribución peribronquial, más evidente en el pulmón izquierdo. No se observan focos de condensación. No se observa derrame pleural ni neumotórax. Grandes vasos mediastínicos de trayecto y calibre conservados. Corazón de tamaño normal. Calcificaciones en arteria coronaria izquierda y arco aórtico. Linfonodos cervicales inferiores izquierdos, de menor tamaño, de hasta 10 mm. Esqueleto sin lesiones destructivas.
IMPRESIÓN: Opacidad en vidrio esmerilado del lóbulo superior derecho sin cambios significativos en los controles. Focos de vidrio esmerilado y condensación con patrón migratorio. Plantean el diagnóstico diferencial entre un compromiso infeccioso recurrente y una neumonía organizada.